Tomografía computada de tórax

Hallazgos:
Árbol traqueo-bronquial principal permeable. Pulmones adecuadamente insuflados, no se observan imágenes de condensación ni nódulos sospechosos. Superficies pleurales y pericardio sin alteraciones. Corazón de tamaño normal. Grandes vasos mediastínicos de trayecto y calibre normales. No se observan linfonodos mediastínicos ni axilares mayores de 10 mm. Persiste leve aumento de tamaño de la glándula tiroides. No se observa lesiones traumáticas ni infiltrativas. Reservorio de quimioterapia, con extremo distal del catéter en aurícula derecha.

Impresión:
Sin hallazgos de diseminación torácica. Bocio leve.